Informe de TC de tórax

Hallazgos:
Árbol traqueo bronquial permeable. Pulmones adecuadamente insuflados. No se observan imágenes de condensación. Pequeña opacidad nodular de aspecto benigno en el LSI (imagen 59). Superficies pleurales y pericardio sin alteraciones. Grandes vasos mediastínicos de trayecto y calibre conservado. No se observan linfonodos mediastínicos aumentados de tamaño. Lesión focal hepática en el lóbulo derecho de 16 mm, sin cambios. Hernia de Bochdalek izquierda, sin cambios a examen previo. Esqueleto torácico sin lesiones evidentes.

Impresión diagnóstica:
Examen sin hallazgos sugerentes de nódulos pulmonares sospechosos.